TC de tórax

Descripción de hallazgos:
Árbol traqueo-bronquial principal permeable. Pulmones adecuadamente insuflados, sin imágenes de condensación. Nódulos pulmonares calcificados de aspecto residual, de 3 a 4 mm de diámetro. Dos nódulos sólidos de 2 mm de diámetro en el segmento anterior del lóbulo superior derecho (imagen 99, 127) inespecíficos. Superficies pleurales sin alteraciones. Corazón de tamaño normal. Derrame pericárdico laminar. Leve dilatación de la aorta ascendente. Ttronco de la arteria pulmonar de calibre normal, mide 23 mm. Ateromatosis aórtica. No se observan linfonodos mediastínicos aumentados de tamaño. Esqueleto torácico sin lesiones de aspecto agresivo.

Impresión diagnóstica:
Pequeños nódulos pulmonares sólidos de naturaleza indeterminada. Ateromatosis aórtica. Leve dilatación de la aorta ascendente. Derrame pericárdico laminar.